Tomografía computada de tórax
Descripción de hallazgos: Árbol tráqueo-bronquial principal permeable. Grandes vasos mediastínicos de trayecto y calibre normal. Persisten sin cambios, opacidades reticulares con áreas en vidrio esmerilado de predominio basal y posterior asociado a bronquiectasias. Enfisema centrolobullilar y paraseptal de predominio en lóbulos superiores. Nódulos pulmonares izquierdos, calcificados, de aspecto benigno, sin cambios. No se observa derrame pleural. Corazón de tamaño normal.
Impresión: Patrón de fibrosis pulmonar, no tipica de UIP, sin cambios respecto a examen previo. Enfisema pulmonar moderado.